Descripción de hallazgos: Tráquea y bronquios principales permeables. Engrosamiento difuso de las paredes bronquiales. Pulmones presentan moderado enfisema centrolobulillar y paraseptal de predominio en lóbulos superiores. Retículo intralobulillar subpleural en lóbulos inferiores, asociados a presencia de escasas bronquiolectasias por tracción. No se observa panalización No se identifica nódulos sospechosos ni focos de condensación. Superficies pleurales y pericárdicas conservadas. Grandes vasos mediastínicos de calibre y trayecto conservado. Ateromatosis valvular aórtica. Placas ateromatosas en el cayado y aorta descendente. Corazón de tamaño normal. Ateromatosis coronaria. Linfonodos mediastínicos menores de 10 mm. Esqueleto visible sin lesiones infiltrativas. Pequeña hernia hiatal por deslizamiento.
Impresión diagnóstica: Moderado enfisema pulmonar. Signos de fibrosis pulmonar leve. Ateromatosis coronaria y aórtica. Pequeña hernia hiatal.